TC DE TÓRAX
HALLAZGOS: Árbol traqueo-bronquial principal permeable. No se observan focos de condensación ni nódulos pulmonares de carácter sospechoso. Moderado - severo enfisema paraseptal y centrolobulillar, predominantemente hacia los lóbulos superiores, con formación de bulas subpleurales. Nódulos centrolobulillares en el lóbulo inferior izquierdo, algunos con configuración en “árbol en brote”. Bronquiectasias y bronquiolectasias por tracción, asociado a bandas parenquimatosas atelectásicas predominantemente en ambos lóbulos inferiores. Derrame pleural bilateral, moderado a derecha y con signos de loculación, y laminar a izquierda. A derecha se asociada a lesiones masiformes redondeadas y espontáneamente densas con epicentro que impresionan en la superficie pleural, con extensión hacia la pared torácica en su aspecto anterior y hacia el mediastino. No se observa derrame pericárdico. Corazón de tamaño aumentado, con calcificaciones en las arterias coronarias. Grandes vasos mediastínicos de calibre y trayecto conservados, con placas ateroma calcificadas en el arco aórtico y el origen de los vasos supraaórticos. Linfonodos subcarinales y paraesofágico aumentados de tamaño, de hasta 12 mm. Fracturas antiguas sus signos de consolidación en el manubrio y cuerpo esternal. Secuelas de fracturas costales posteriores izquierdas.
IMPRESIÓN DIAGNÓSTICA: Nódulos centrolobulillares en el lóbulo inferior izquierdo, compatible con focos de bronquiolitis. Moderado - severo enfisema pulmonar. Lesiones masiformes que impresionan con epicentro en la pleura, con extensión hacia la pared torácica derecha y mediastino, posiblemente de origen neoplásico. Derrame pleural bilateral, moderado a derecha con signos de loculación y lámina izquierda. Ateromatosis aortocoronaria. Adenopatías mediastínicas de naturaleza indeterminada.